Tomografía computada de tórax

Hallazgos:
Arbol traqueobronquial principal permeable. Adecuada expansión de ambos campos pulmonares. No se observan imágenes de condensación, ni compromiso intersticial. Nodulo de 4 mm en el lobulo medio, nodulo de 2 mm basal lateral del LID. Vasos mediastínicos de calibre y trayecto conservado. No se observan adenopatías mediastínicas. Cámaras cardiacas de tamaño normal. No hay derrame pleural ni neumotórax.

Impresión diagnóstica:
Pequeños Nódulos pulmonares de aspecto benigno dado su tamaño. Sin signos de enfermedad insterticial.